Informe de TC de tórax

Descripción de hallazgos:
Tráquea y bronquios principales permeables y de calibre normal. Presenta pequeños divertículos en tráquea y bronquios principales. Persisten múltiples nódulos y micronódulos de distribución aleatoria difusa y bilateral, que impresiona no presentar cambios significativos respecto al estudio previo. No se observa condensación, derrame pleural ni neumotórax. Tejido tímico remanente sin variación. No se observa linfonodos mediastínicos mayores a 10 mm. Grandes vasos mediastínicos de trayecto normal. La arteria pulmonar presenta leve dilatación de hasta 26 mm. Corazón de tamaño normal. Sin derrame pleural. Esqueleto torácico sin lesiones infiltrativas.

Impresión diagnóstica:
Nódulos y micronódulos de distribución miliar compatible con metástasis, sin cambios respecto a estudio del 03/09/2018.